Hallazgos: Se logra adecuado contraste a nivel de arteria pulmonar y ramas segmentarias. No se observan defectos de llene sugerentes de trombos. Arteria pulmonar a nivel de la bifurcación de calibre normal. Cámaras cardiacas de tamaño normal, sin desviación de septo y con relación VD/VI menor a 1. Aorta torácica de trayecto y calibre normal. Arterias bronquiales de calibre conservado. Árbol tráqueo-bronquial principal permeable. Condensaciones bilaterales de predominio central, parcheado, con focos de densidades en vidrio esmerilado, de predominio en los lóbulos superiores, de densidad homogéneas, sin focos sugerentes de necrosis. Derrame pleural derecho leve. Atelectasia basal posterior bilateral. No se observa linfonodos mediastínicos aumentados de tamaño. Linfonodos del tejido adiposo epipericárdico levemente aumentados de tamaño. Tubo endotraqueal a 33 mm de la carina. Catéter venoso central yugular derecho, con extremo en tronco venoso innominado. Sonda esofágica con extremo en estómago.
Impresión diagnóstica: Examen negativo para tromboembolismo pulmonar o sangramiento activo. Focos de condensación bilaterales, con densidades parcheadas en vidrio esmerilado que pueden corresponder a focos de hemorragia alveolar, sin embargo no se puede descartar un posible origen infeccioso dentro de las posibilidades diagnósticas. Derrame pleural derecho.